Hallazgos:
Examen técnicamente adecuado, con buena opacificación de la arteria pulmonar y sus ramas. No se observan defectos de llene en el árbol arterial pulmonar compatibles con trombos. Tronco de la arteria pulmonar de 23mm de diámetro. Cámaras cardiacas de tamaño conservado, con relación VD/VI < 1. Grandes vasos mediastínicos de calibre normal. Elongación de la aorta torácica. Placas hipodensas y parcialmente calcificadas parietales marginales en el arco aórtico y ahora descendente. Arterias bronquiales de calibre normal, miden hasta 1.9mm. Se identifica una rama de la aorta descendente que irriga el bronquio segmentario apical para el lóbulo superior derecho, que se encuentra prominente, mide hasta 2.4mm. No se observan linfonodos mediastínicos aumentados de tamaño. Superficies pleurales y pericardio sin alteraciones. Árbol traqueo-bronquial principal permeable. Secreciones mucosas en traquea cercano a la carina. Atelectasia del segmento apical del lóbulo superior derecho y parcial de segmento anterior, con bronquiectasias varicosas en el segmento apical, y cilíndricas en el segmento anterior. En el segmento posterior de dicho lóbulo, se observan nódulos centrolobulillares de hasta 4mm en el trayecto del bronquio en su aspecto distal, sugerente de impactación mucosa. Nódulo parcialmente calcificado ubicado en el segmento superior del lóbulo inferior derecho de 7mm. Pequeñas hernias de Bochladek bilaterales. Esqueleto torácico sin lesiones traumáticas ni infiltrativas evidentes.

Impresión:
Examen sin evidencias de tromboembolismo pulmonar. Prominencia de arteria que irriga el bronquio segmentario del segmento apical del lóbulo superior derecho. Enfermedad de la vía aérea grande y pequeña, caracterizada por bronquiectasias varicosas y cilíndricas asociado a impactación mucosa. Nódulo indeterminado del lóbulo inferior derecho.